TC DE TÓRAX
HALLAZGOS: Árbol tráqueo-bronquial principal permeable. Leve engrosamiento bronquial. Pulmones bien insuflados, sin imágenes de condensación. Se observan tenues imagenes en vidrio esmerilado, en ambos lóbulos inferiores de predominio periférico, asociado a engrosamiento septal aislado. Múltiples nódulos calcificados de hasta 2 mm, en lóbulo superior derecho, segmento lateral del lóbulo medio, segmento basal antero medial del LII. Y un nódulo intracisural izquierdo de 3 mm. No se observa derrame pleural. Grandes vasos mediastínicos de trayecto y calibre normal. Ateromatosis cálcica de arco aórtico y aorta torácica. Corazón de tamaño normal. Pequeños linfonodos menores de 10 mm, algunos calcificados, infracarinales e hiliares izquierdos. Pequeña hernia de Bochdaleck derecha, con contenido de tejido adiposo. Fracturas costales bilaterales antiguas. Signos de osteodistrofia renal.
IMPRESIÓN: Leve vidrio esmerilado basal de aspecto inflamatorio. Ateromatosis aortica. Pequeña hernia de Bochdaleck.